Informe de TC de tórax
Descripción de hallazgos: Pulmones adecuadamente insuflados. No se observa imágenes de condensación. No se observa derrame pleural ni neumotórax. Grandes vasos mediastínicos de trayecto y calibre normales. Corazón de tamaño normal. Linfonodos mediastínicos de tamaño normal. Pequeñas imágenes nodulares hipodensas en el lóbulo tiroideo izquierdo. Hernias diafragmáticas posteriores bilaterales con contenido adiposo.
Impresión diagnóstica: Examen sin evidencias de diseminación intratorácica de enfermedad de base. Pequeños nódulos tiroideos izquierdos.